TC de tórax

Hallazgos:
Aorta torácica permeable, sin hematoma ni flap de disección. Medidas de la aorta: Segmento Medida (mm) Anillo valvular aórtico 23 x 24 Porción sinusal 45 x 47 Unión sino-tubular 40 x 45 Aorta ascendente proximal 35 x 36 Aorta ascendente distal 28 x 29 Arco aórtico transverso 23 Arco aórtico distal 24 Istmo 2 Aorta descendente 29 Aorta infradiafragmática 17 En istmo aórtico se encuentra estrechamiento abrupto del lumen hasta 2 mm, con paso filiforme del medio de contraste hacia aorta descendente. Dilatación y tortuosidad de arterias mamarias, bronquiales e intercostales, con compromiso de las ramas superficiales de la pared torácica. Dilatación de arterias subclavias. Tronco de la arteria pulmonar de 28 mm de diámetro, sin trombos en sus ramas principales. Válvula protésica aórtica. Aurícula izquierda levemente aumentada de tamaño. Aumento de grosor de las paredes del VI hasta 13 mm. Aorta con algunas placas calcificadas en su pared. Placas de ateroma en arterias coronarias, destacando una placa parcialmente calcificada en el origen de la arteria CD. Linfonodos mediastínicos de tamaño normal. No se observa derrame pleural ni pericárdico. Árbol traqueo-bronquial principal permeable, la tráquea se encuentra levemente desplazada y comprimida por el segmento proximal del tronco arterial braquiocefálico derecho. Pulmones sin imágenes de condensación ni nódulos sospechosos. Mínimo enfisema centrolobulillar. Esqueleto torácico sin lesiones traumáticas ni destructivas. Los bordes inferiores de los arcos costales presentan algunos notch en relación a colaterales arteriales descritas previamente. Alambres de esternotomía continuos. Pequeño nódulo hipodenso tiroideo derecho.

Impresión diagnóstica:
Coartación aórtica, con extenso desarrollo de colaterales, según lo descrito. Ateromatosis aorto-coronaria. Cardiomegalia, con dilatación de aurícula izquierda. Hipertrofia ventricular izquierda.